Tomografía computada de tórax

Hallazgos:
Tráquea y bronquios permeables. Tubo traqueal bien situado. Leve a moderado neumotórax derecho. Mínimo neumotórax izquierdo. Derrame pleural bilateral mayor a izquierda asociado a condensación atelectásica en los lóbulos inferiores. No se observan otros focos de condensación. Moderado enfisema mediastínico. En el mediastino superior prevascular se observa líquido en un área de 6,4 x 1,5 cm aproximadamente, que presenta una densidad de hasta 40 UH y pueden corresponder a restos hemáticos. Con uso de contraste endovenoso no se observa encapsulamiento. Corazón aumentado de tamaño. Leve derrame pericárdico En la pared torácica destaca moderado enfisema subcutáneo derecho y en la región anterior esternal. Suturas metálicas esternales continuas.